TC de tórax
Hallazgos: Tráquea y bronquios permeables y de calibre normal. Dos nódulos de 3 mm en el segmento anterior del lóbulo superior derecho. No se observan otros nódulos pulmonares No se observan focos de condensación. Superficies pleurales normales. Grandes vasos de configuración y calibre conservado. La arteria pulmonar principal mide 23 mm. Corazón de tamaño normal. Linfonodos hiliares y mediastínicos sin alteraciones.
Impresión: Pequeños nódulos pulmonares derechos de naturaleza indeterminada.